Informe de TC de tórax

Hallazgos:
Aorta torácica permeable, con trayecto tortuoso. Calcificación de velos valvulares aórticos, lo que corresponde a un score de calcio valvular de 6456 UA. El área de planimetría es de 1,1 cm2. Múltiples placas aórticas parietales calcificadas y no calcificadas, así como en vasos supraaórticos. En la aorta descendente se observa proximalmente placas no calcificadas ulceradas y un trombo mural no calcificado en la porción supradiafragmática, de bordes irregulares, ulcerado, que determina una estenosis de hasta 50%. No se observa flap de disección ni hematomas parietales. MEDIDAS DE LA AORTA TORÁCICA: Segmento|Medida (mm)| Anillo valvular aórtico|24 x 31| Área anillo valvular aórtico|563 mm2| Perímetro anillo valvular aórtico|86| Porción sinusal|39-39-41| Unión sino-tubular|35| Aorta ascendente proximal|42 x 41| Aorta ascendente distal|39| Arco aórtico transverso|34| Istmo |35| Aorta descendente|34| Tronco de la arteria pulmonar de 36 mm de diámetro. Corazón de tamaño normal. Extensas calcificaciones en arterias coronarias, con emergencia de la izquierda a 15 mm del anillo valvular y la derecha a 18 mm. Mínima dilatación aneurismática apical de 6 mm. MEDIDAS DE AORTA ABDOMINAL Y TERRITORIO ILIOFEMORAL Múltiples placas de ateroma parietales calcificadas y no calcificadas, destaca un trombo inmediatamente proximal a la emergencia de la arteria renal izquierda que determina una estenosis moderada, con un diámetro aórtico mínimo a este nivel de 10 mm. Aneurismas fusiformes de ambas arterias iliacas comunes con un diámetro máximo de 24 mm a derecha y 20 mm a izquierda, placas de ateroma parcialmente calcificadas que no determinan estenosis mayores del 10%. La arteria iliaca externa derecha se encuentra permeable, 80 mm distal a su origen presenta una placa heterogénea que determina estenosis de hasta un 60%, con un diámetro mínimo de 5 mm. Arterias femoral común y superficial derechas permeables, con múltiples placas de ateroma parcialmente calcificadas que determinan estenosis menores del 10%. Arterias iliaca externa, femoral común y femoral superficial izquierdas permeables, con múltiples placas de ateroma, en el origen de la arteria femoral común se identifica una estenosis de un 50%. La arteria ilíaca común izquierda de un diámetro mínimo de 5,4 mm. MEDIDAS DE ARTERIAS SUBCLAVIAS Y CAROTIDAS Ambas se observan permeables, de trayecto tortuoso y más acentuado a derecha. La arteria subclavia izquierda presenta un diámetro mínimo de 9 mm. La arteria subclavia derecha tiene un diámetro mínimo de 7.5 mm. La carótida común derecha tiene un diámetro menor de 8 mm al igual que la izquierda.